Tomografía computada de tórax
Descripción de hallazgos: Tráquea y bronquios principales permeables. Estructuras vasculares mediastínicas de trayecto y calibre normales. Ateromatosis aórtica y coronaria. No se observa linfonodos mediastínicos aumentados de tamaño. Escasas imágenes de enfisema centrolobulillar y paraseptal. Densidades centrolobulillares tenues en ambos lóbulos superiores. No se observan nódulos pulmonares sospechosos. Pequeña placa de engrosamiento pleural en el sector basal posterior izquierdo de aspecto inespecífico.
Impresión diagnóstica: Trazas de enfisema centrolobulillar y paraseptal. Tenues densidades centrolobulillares posiblemente en relación a bronquiolitis respiratoria asociada a hábito tabáquico. Ateromatosis aórtica y coronaria.